DESCRIPCIÓN DE HALLAZGOS: Ascenso diafragmático derecho. Árbol traqueo bronquial principal permeable. No se observan imágenes de condensación. Derrame pleural laminar bilateral y atelectasias subsegmentarias bibasales, mayor a derecha. Pequeño nódulo calcificado de 3 mm en el segmento superior del lóbulo inferior derecho (imagen 78), benigno. Superficies pleurales y pericardio sin alteraciones. Corazón de tamaño normal. Calcificaciones de arterias coronarias. Tronco de arteria pulmonar de calibre conservado. Placas de ateroma parietales en el arco aórtico y troncos supraaórticos, con compromiso aproximadamente del 50% del calibre del lumen del origen de la arteria subclavia izquierda. No se observa linfonodos mediastínicos mayores a 10 mm. Esqueleto torácico sin lesiones traumáticas ni infiltrativas evidentes. Catéter venoso central yugular derecho, con extremo distal en vena braquiocefálica derecha. Parénquima tiroideo heterogéneo, con algunas imágenes hipodensas.
IMPRESIÓN: Derrame pleural laminar bilateral y atelectasias bibasales. Ateromatosis aortocoronaria y de troncos supraaórticos, con estenosis aproximadamente del 50% del origen de la arteria subclavia izquierda.